Tomografía computada de tórax
Descripción de hallazgos: En el segmento apical del lóbulo superior derecho se observa una masa cavitada, de márgenes espIculados, de aproximadamente 40 mm de diámetro, que contacta ampliamente con la superficie pleural, invadiendo la pared torácica en el vértice. Engloba parcialmente la arteria subclavia sin invadir su lumen y aparentemente compromete las raíces C8-T1 del plexo braquial. En el núcleo de este lóbulo se observa una segunda masa de 31 mm de diámetro, que amputa el bronquio del segmento apical y estrecha el lumen del bronquio lobar, con engrosamiento de su pared posterior así como de la pared posterior del bronquio fuente hasta el nivel de la carina. Linfonodos paratraqueales derechos superiores e inferiores. Los superiores no sobrepasan los 10 mm de diámetro. El inferior mide 13 mm de diámetro y su contorno se observa mal definido lo que sugiere extensión extracapsular. En mediastino contralateral se observa linfonodos aortopulmonares menores de 5 mm en el eje menor. Enfisema centrolobulillar predominantemente en lóbulos superiores. Grandes vasos mediastínicos de trayecto y calibre normal. No se observa derrame pleural. Corazón de tamaño normal. Masa de 6 cm de diámetro en la glándula SSRR izquierda, con centro hipodenso y realce periférico.
Impresión: Masas pulmonares de aspecto neoplásico en LSD, con probable extensión hacia la carina de la lesión central y probable compromiso de arteria subclavia y raíces inferiores del plexo braquial de la lesión del vértice. Adenopatías mediastínicas ipsilaterales. Masa SSRR izquierda, compatible con implante secundario. ,